TC de tórax

Hallazgos:
Árbol traqueo-bronquial principal permeable. Pulmones adecuadamente insuflados, sin imágenes de condensación ni nódulos sospechosos. Pequeño nódulo calcificado en el lóbulo inferior izquierdo, benigno. Superficies pleurales y pericardios sin alteraciones. Corazón de tamaño normal. Grandes vasos mediastínicos de trayecto y calibre normales. No se observan adenopatías mediastínicas. Algunos linfonodos calcificados axilares. Abundante tejido tímico en el mediastino anterior, de morfología algo nodular, mide aproximadamente 29 mm, contacta la vena innominada. Esqueleto torácico sin lesiones traumáticas ni destructivas. Clips quirúrgicos en lecho vesicular.

Impresión diagnóstica:
Tejido tímico en mediastino anterior que impresiona mayor a lo esperado para la edad de la paciente, que puede corresponder a hiperplasia o ser de origen neoplásico. Se sugiere complementar estudio con RM de mediastino.